Informe de TC de tórax

Descripción de hallazgos:
Tráquea y bronquios permeables y de calibre normal. En el parénquima pulmonar no se observan nódulos ni focos de condensación. Superficies pleurales normales. Grandes vasos de configuración y calibre conservado. Corazón de tamaño normal. No se observan linfonodos hiliares o mediastínicos aumentados de tamaño. Glándulas suprarrenales normales.

Impresión diagnóstica:
Examen sin evidencias de diseminación secundaria intratorácica.